TC de tórax
Hallazgos: Examen técnicamente adecuado, con buena opacificación de la arteria pulmonar y sus ramas. Defecto de llenado parcial de ambas arterias pulmonares principales compatible con trombo que cabalga en tronco pulmonar. Se extiende a ramas segmentarias de ambos lobulos superiores e inferiores. Tronco de la arteria pulmonar de calibre normal ( 24 mm). Dilatación del VD, con relación VD/VI >1. Calcificación de arterias coronarias. Aorta de trayecto y calibre normales. Ateromatosis aórtica. Discreto aumento de tamaño de algunos linfonodos mediastinicos. Superficies pleurales y pericardio sin alteraciones. Numerosos focos de tenues opacidades en vidrio esmerilado en todos los lóbulos pulmonares y algunas bandas atelectasicas subpleurales. Árbol traqueo-bronquial principal permeable.
Impresión: Tromboembolia pulmonar aguda con signos de sobrecarga ventricular derecha. Ateromatosis coronaria. Numerosos focos de atenuación en vidrio esmerilado bilaterales. Considerar la posibilidad de Neumonia COVID-19.